Tomografía computada de tórax

Descripción de hallazgos:
Tráquea y bronquios permeables. Tráqueocele derecho, sin cambios al comparar con estudio anterior. Secreciones bronquiales. Importante enfisema pulmonar centrolobulillar bilateral, difuso. Disminución de volumen y bronquiectasias en el lóbulo medio. Bronquiectasias en el lóbulo inferior derecho, cilíndricas y quísticas. Leve derrame pleural izquierdo. Opacidades de relleno alveolar y bandas atelectásicas en el lóbulo superior izquierdo que no estaban presentes en el estudio previo del año 2008, pueden corresponder a un compromiso infeccioso a este nivel. En los grandes vasos destaca placas calcificadas en la pared aórtica y en arterias coronarias. Dilatación de aorta torácica descendente, inmediatamente por sobre el hiato aórtico con un diámetro máximo de 63 mm. También se observa dilatación de aorta abdominal con un diámetro de hasta 7.4 cm. en la porción visible. Corazón de tamaño normal. Linfonodos mediastínicos e hiliares sin alteraciones.

Impresión:
Enfisema pulmonar. Bronquiectasias en el lóbulo medio y el lóbulo inferior derecho, sin cambios significativos al comparar con estudio anterior. Opacidades de relleno alveolar en el lóbulo superior izquierdo que pueden corresponder a un compromiso infeccioso. Leve derrame pleural izquierdo. Aneurisma de aorta torácica y abdominal.